TC DE TÓRAX

HALLAZGOS:
Tráquea y bronquios principales permeables. Pequeños traqueoceles y broncoceles del bronquio fuente izquierdo. No se observa foco de condensación. Leve engrosamiento intersticial bilateral. Quiste pulmonar del lóbulo superior izquierdo sin cambios. Algunas tenues áreas de vidrio esmerilado del lóbulo superior derecho, de menor número y extensión a relación a examen previo. No se observa nódulos pulmonares mayores de 4 mm. Pleura pericardio sin alteraciones. Corazón de tamaño normal. Grandes vasos mediastínicos de calibre y trayecto normales. Linfonodos mediastínicos e hiliares menores de 10 mm. Catéter venoso central yugular interno derecho con reservorio en hemitórax superior derecho y extremo distal en vena cava superior. Secuelas de fracturas costales anteriores derechas.

IMPRESIÓN:
Significativa disminución de las áreas de vidrio esmerilado bilaterales. Resto sin cambios significativos.